TC de tórax

Hallazgos:
Árbol tráqueo - bronquial principal permeable. Pulmones sin imágenes de condensación, no se observa nódulos mayores de 4 mm. Superficies pleurales y pericardio sin alteraciones. Corazón de tamaño normal. Grandes vasos mediastínicos de trayecto y calibre normales. Placas de ateroma parcialmente calcificadas aórticas. No se observa linfonodos mediastínicos aumentados de tamaño. Esqueleto torácico sin lesiones traumáticas.

Impresión:
Ateromatosis de la aorta.